Descripción de hallazgos: Condensación y atelectasia de los lóbulos inferiores. Focos de condensación bilaterales perihiliares simetricos. Derrame bilateral moderado a izquierda y severo a derecha. No se observa neumotórax. Tronco de la arteria pulmonar mide 30 mm. Aorta torácica de calibre conservada, con placas de ateroma parietales calcificados y en troncos supraaórticos. Corazón aumentado de tamaño. Calcificaciones en arterias coronarias. Prótesis aórtica y mitral. Leve cantidad de líquido pericárdico. Linfonodos supraclaviculares, mediastínicos paratraqueales superiores e inferiores bilaterales, prevasculares, subaróticos, periesofágicos, paraaórticos y subcarinales aumentados de tamaño hasta 12 mm. Alambre de cerclajes esternales continuos. Electrodos epicárdicos. Catéter venoso yugular derecho con extremo en vena cava superior. Sonda enteral con extremo infradiafragmático. Corchetes metálicos en plano dérmico de la línea media.
Impresión diagnóstica: Condensación y atelectasia de los lóbulos inferiores. Focos de condensación perihiliares que pueden corresponder a edema o bronconeumonia. Derrame pleural bilateral mayor a derecha. Ateromatosis cálcica aórtica, de tronco supraaórtico y de arterias coronarias. Adenopatías supraclaviculares, mediastínicas y retroperitoneales. Leve derrame pericárdico.